Tomografía computada de tórax
Descripción de hallazgos: En el tercio distal del esófago y en la unión gastroesofàgica se observa un engrosamiento parietal segmentario, de aproximadamente 90 mm de longitud, circunferencial, estenosante, con realce parietal heterogéneo. En su aspecto anterior, la lesión descrita impresiona contactar con el pericardio adyacente, sin un evidente plano de clivaje. Que miocardio de grosor en el conservado. Àrbol tràqueo bronquial principal permeable, con algunas secreciones. No se observa imágenes de condensación. Leve a moderado enfisema paraseptal y centrolobulillar bilateral. Nòdulo sólido de 10 mm adyacente a la cisura oblicua izquierda (imagen 231) de contorno bien definido y homogéneo. Superficies pleurales y pericardio sin alteraciones. Corazón de tamaño normal. Calcificaciones en la válvula aórtica. Grandes vasos mediastínicos de calibre y trayecto normales. Tronco de la arteria pulmonar de 21 mm de diametro. Calcificaciones en el anillo mitral, en vasos coronarios y en la aorta. Adenopatías subcarinal de hasta 18 mm de diámetro menor. Linfonodos hiliares prominentes, menores de 10 mm. Glándula tiroides aumentada de tamaño en forma difusa. Esqueleto torácico sin lesiones destructivas evidentes. Cambios degenerativos espondilóticos multisegmentarios.
Impresión: Engrosamiento parietal del esófago distal de aspecto neoplásico. Nódulo pulmonar izquierdo de naturaleza indeterminada. Adenopatía subcarinal. Enfisema pulmonar Ateromatosis aorto-coronaria.